HALLAZGOS:
Vía aérea principal permeable. Bronquiectasias cilíndricas en los lóbulos inferiores y lóbulo medio. No se observa focos de condensación ni nódulos pulmonares de carácter sospechoso. Imágenes tenues en vidrio esmerilado peribroncovasculares y en banda en el lóbulo superior derecho y los lóbulos inferiores, inespecíficas. Quistes pulmonares bilaterales, de distribución aleatoria, con predominio de las bases, algunos con calcificaciones, similares en número, algunos de leve mayor tamaño, especialmente a izquierda. Área de fibrosis subpleural en el lóbulo medio, de leve mayor tamaño. No se observa neumotórax ni derrame pleural. Venas yugulares internas persisten filiformes, la vena subclavia izquierda está permeable y de calibre normal (8 mm), la vena subclavia derecha permeable, discretamente disminuida de calibre respecto a su contralateral (6 mm). También están disminuidas de calibre las venas braquiocefálicas y la vena cava superior (5 mm sobre el cayado de la vena ácigos), pero permeables, lo que se asocia desarrollo de colaterales venosas en el mediastino, en la pared torácica y dilatación de las venas mamarias. Fina imagen lineal hipodensa central en el lumen de la vena braquiocefálica izquierda, compatible con trombo residual. La aorta y tronco arterial pulmonar de calibre normal. Placas de ateroma calcificadas parietales aórticas. Corazón de tamaño conservado, no se observa derrame pericárdico. Extensas calcificaciones en arterias coronarias. Pequeños linfonodos retrocrurales derechos de hasta 7 mm. Aumento difuso de tamaño de la glándula tiroides. Persisten nódulos sólidos infratiroideo derecho de 16 mm y mediastínico superior, detrás del manubrio esternal de 11 mm con realce homogéneo, compatibles con tejido paratiroideo, según estudios previos. Alteración difusa de la densidad ósea, en contexto de nefropatía crónica, se asocia a acuñamientos de cuerpos vertebrales T11 y T11, con leve pérdida del alineamiento del muro posterior y de fracturas costales antiguas bilaterales. Atrofia renal bilateral acentuada.

IMPRESIÓN:
Trombosis venosa crónica yugular interna y braquiocefálica bilateral, así como de vena cava superior, según lo descrito. Bronquiectasias bilaterales. Enfermedad pulmonar quística, con leve aumento de tamaño de algunos quistes basales izquierdos. Ateromatosis aortocoronaria. Bocio difuso.